TOMOGRAFÍA COMPUTADA DE TÓRAX
HALLAZGOS: Vía aérea principal permeable. No se identifican imágenes de condensación ni nódulos sospechosos. No se reconoce derrame pleural. Grandes vasos mediastínicos de calibre y trayecto conservados. Corazón de tamaño normal. No se reconoce derrame pericárdico. No se observan adenopatías mediastínicas. Esqueleto sin lesiones infiltrativas.
IMPRESIÓN: Examen sin evidencia de diseminación torácica.